Informe de TC de tórax

Descripción de hallazgos:
Examen limitado técnicamente por artecfacto de movilidad del paciente. Tubo endotraqueal con su extremo distal a 14 mm de la carina. Pulmones hipoinsuflados. Extenso derrame pleura bilateral, sin signos de loculación, con atelectasia pasiva del parénquima adyacente de los lóbulos superiores y condensación y atelectasia global de los lóbulos inferiores. No se observa nódulos mayores a 4 mm. Corazón de tamaño normal, con un derrame laminar pericárdico. Grandes vasos mediastínicos de calibre y trayecto conservado. Se identifica dos catéteres venosos centrales, uno con extremo distal en vena cava superior y otro en aurícula derecha. Sonda enteral con extremo distal en estómago. Esqueleto óseo sin lesiones destructivas ni traumáticas evidentes. Espondilosis dorsal.

Impresión diagnóstica:
Extenso derrame pleural bilateral. Condensaciones atelectásicas de ambos lóbulos inferiores. Tubo endotraqueal en posición baja.